TC de tórax

Hallazgos:
Aorta torácica de calibre y trayecto conservados en todos sus segmentos. Presenta en su interior prótesis endovascular, la cual tiene anclaje proximal a nivel del origen de la arteria subclavia izquierda, y extremo distal en la aorta descendente a nivel de T8. Esta no presenta signos de endoleaks, y el falso lumen excluido ya no es visible, por lo que se presume completamente colapsado, remodelado. Tortuosidad con angulación localizada en la aorta descendente distal. Los troncos supraaórticos presenta origen conjunto de arteria innominada carotídea izquierda, que son permeables, sin evidencia de disección ni hematoma mural. La arteria subclavia izquierda se encuentra cubierta por la prótesis, aunque parece existir flujo anterógrado. A nivel cervical destaca la presencia de un by-pass entre carótida común y subclavia izquierdas, el cual se encuentra permeable. Medidas de la aorta: Segmento Medida (mm) Anillo valvular aórtico 24 Porción sinusal 34 Unión sino-tubular 30 Aorta ascendente proximal 30 Aorta ascendente distal 34,6 Arco aórtico transverso 31,5 Arco aórtico distal 31 Istmo 27 Aorta descendente 31 Aorta infradiafragmática 26 Aorta a la altura del tronco celíaco 23 Aorta a la altura de la arteria mesentérica superior 20 Aorta a la altura de las arterias renales 20 Aorta infrarrenal 19 Tronco de la arteria pulmonar de 29 mm de diámetro. Corazón de tamaño normal. Placas ateromatosas parcialmente calcificadas en arterias coronarias. Linfonodos mediastínicos de tamaño normal. Superficies pleurales y pericardio sin alteraciones. Árbol traqueo-bronquial principal permeable. Pulmones poco insuflados, sin imágenes de condensación ni nódulos. Esqueleto torácico sin lesiones destructivas.

Impresión:
Control de tratamiento de disección aórtica, que muestra endoprótesis bien expandido, sin evidencia de complicación. Colapso completo del falso lumen, y remodelación de la aorta torácica, que actualmente no muestra imagen de disección, hematoma mural, ni dilataciones. Puente carotido-subclavia izquierda permeable.